TC de tórax

Antecedentes:
Cáncer de colon. Se dispone estudio previo del 14 de enero de 2019 para comparar.

Hallazgos:
Vía aérea principal permeable. Traqueocele en el aspecto posterolateral derecho de la tráquea. No se observa focos de condensación. Los nódulos pulmonares sub-sólidos de 8 mm en segmento basal posterior del lóbulo inferior derecho y segmento basal lateral del inferior izquierdo (imagen 225, 197), sin cambios. También los nódulos sólidos de 4 mm en los segmentos basales lateral y anteromedial del lóbulo inferior izquierdo (imágenes 253 y 224), no presentan cambios. No se han agregado nuevos nódulos pulmonares. Superficies pleurales y pericardio sin alteraciones. Corazón de tamaño normal. Grandes vasos mediastínicos de trayecto y de calibre normales. Tronco arteria pulmonar de 24 mm de diámetro. Reservorio quimioterapia en extremidad superior derecha con extremo de catéter venoso central en vena cava superior. No se observan linfonodos mediastínicos aumentado de tamaño. Esqueleto torácico sin lesiones óseas traumáticas ni destructivas. Prótesis mamarias bilaterales.

Impresión diagnóstica:
Pequeñas opacidades nodulares pulmonares bilaterales estables. No se han agregado nuevos nódulos pulmonares.